INFORME DE TC DE TÓRAX

DESCRIPCIÓN DE HALLAZGOS:
Árbol traqueo-bronquial principal permeable. No se observan imágenes de condensación. Extenso enfisema centrolobulillar. Atelectasias bibasales. Moderado derrame pleural bilateral, mayor a derecha. No se observa derrame pericárdico. Corazón de tamaño aumentado. Marcapaso en el tercio superior del hemitórax izquierdo con cables de electrodos continuos con extremos distales en aurícula y VD. Grandes vasos mediastínicos de calibre normales. Calcificación de arterias coronarias. Ateromatosis calcificada aórtica y de vasos supraaórticos. No se observan linfonodos mediastínicos aumentados de tamaño. Leve aplastamiento del cuerpo vertebral L1, asociado a cambios degenerativos de columna dorsolumbar.

IMPRESIÓN:
Moderado derrame pleural bilateral, mayor a derecha. Enfisema pulmonar severo, atelectasias basales. Cardiomegalia. Ateromatosis cálcica aortocoronaria y de vasos supraaórticos. Leve aplastamiento del cuerpo vertebral L1, asociado a cambios degenerativos de columna dorsolumbar.